TC de tórax
Hallazgos: Tráquea y bronquios principales permeables. Cambios cicatriciales en ambos ápices pulmonares. En ambos campos pulmonares persisten numerosos nódulos sólidos, el de mayor tamaño continúa siendo el del segmento basal lateral derecho yuxta pleural de 8 mm, todos sin cambios significativos. Grandes vasos mediastínicos de calibre y trayecto conservado. No se identifican linfonodos mediastínicos ni hiliares aumentados de tamaño. Corazón de tamaño normal. Pericardio sin alteraciones. No se observa derrame pleural ni neumotórax. Persiste engrosamiento pleural a izquierda con algunas imágenes hiperdensas subpulmonares, que impresionan corresponder a material de sutura. Signos de mastectomía izquierda. No se identifican lesiones traumáticas ni destructivas en el esqueleto óseo torácico.
Impresión diagnóstica: Control de nódulos pulmonares bilaterales, sin cambios significativos respecto a estudio previo.